Informe de TC de tórax

Descripción de hallazgos:
Se obtuvo una representación adecuada del tronco y las ramas de la arteria pulmonar. El tronco de la arteria pulmonar tiene un calibre de 28 mm. Se identifica las ramas intrapulmonares, que son permeables, no presentan defectos de llene, segmentos ocluidos ni estenóticos. La aorta torácica es de calibre normal, con acentuada calcificación parietal en el arco. Las arterias bronquiales no son hipertróficas. Corazón de tamaño globalmente aumentado, con dilatación de la aurícula izquierda. No hay derrame pericárdico. Tráquea y bronquios principales permeables. La atenuación del parénquima pulmonar es levemente inhomogénea, aparentemente por un aumento de la densidad de las regiones perihiliares, nódulo pulmonar pulmonar subpleural de forma triangular, segmento posterior del lóbulo inferior derecho, de aproximadamente 6 mm. No hay adenopatías mediastínicas ni supraclaviculares.

Impresión diagnóstica:
Examen sin evidencias de trombo embolismo pulmonar, actual, así como tampoco TEP crónico. Cardiomegalia global, crecimiento aurícula izquierda. Ateromatosis calcificada de la aorta torácica.